Descripción de hallazgos: Traquea y bronquios permeables, de calibre conservado. Persisten dos pequeños nódulos pulmonares en el lóbulo inferior izquierdo, sin cambios al comparar con estudio anterior. No se observa la aparición de otros nódulos. No se observan focos de condensación. Superficies pleurales normales. Corazón y grandes vasos sin cambios. No se observan adenopatías hiliares o mediastínicas. No se identifican lesiones óseas.
Impresión diagnóstica: Pequeños nódulos pulmonares sin cambios.